Tomografía computada de tórax
Descripción de hallazgos: Tráquea y bronquios principales permeables. No se observan imágenes de condensación. Numerosos nódulos y opacidades nodulares bilaterales de distribución al azar, los de mayor tamaño a derecha de 7 mm en segmento basal lateral (imagen 246) y a izquierda de 8 y 10 mm en segmento basal posterior (imagen 234 y 214 respectivamente). También se observan nódulos derechos adosados a las cisuras y de morfología poligonal, que pueden corresponder a linfonodos intrapulmonares. Arco aórtico a derecha con arteria subclavia izquierda aberrante. Aorta con trayecto descendente retro esofágico. Las arterias carótidas comunes y la arteria subclavia derecha se originan del arco a derecha. Escasas placas ateromatosas en arco aórtico y arteria subclavia izquierda. Trayecto rudimentario del ligamento del ductus arterioso entre arteria subclavia derecha y arteria pulmonar, no permeable. Tronco de la arteria pulmonar mide 24 mm. Corazón de tamaño normal. Pericardio sin alteraciones. No se observa derrame pleural. No se identifican linfonodos mediastínicos mayores de 10mm. Esqueleto torácico sin lesiones de aspecto infiltrativo evidentes. Cambios degenerativos en columna dorsal.
Impresión: Nódulos pulmonares bilateralesalgunos benignos y otros que podrían corresponder a lesiones secundarias. Arco aórtico a derecha con arteria subclavia izquierda aberrante. Leve ateromatosis aórtica y de vasos supraaórticos.